Informe de TC de tórax

Antecedentes clínicos:
Obstrucción intestinal por de unidad inguinal. Resección intestinal. Colección en el cuadrante inferior izquierdo. Reacción inflamatoria sistémica persistente.

Hallazgos:
Tráquea y bronquios permeables. Leve enfisema pulmonar. No se observan focos de condensación o nódulos mayores de 4 mm. Banda atelectásicas basales bilaterales, mayor a derecha. Superficies pleurales normales. Vía venosa en vena cava superior. Trombo adherido al extremo de catéter con gas en su interior. Aorta torácica y arteria pulmonar de calibre conservado. No se observan evidentes imágenes de trombos. Corazón de tamaño normal. Linfonodos hiliares y mediastínicos sin alteraciones. Estructura ósea sin lesiones destructivas o infiltrativas.

Impresión:
Trombo adherido al catéter venoso central en su extremo distal. Banda atelectásicas subsegmentarias basales.